INFORME DE TC DE TÓRAX

DESCRIPCIÓN DE HALLAZGOS:
Árbol traqueo-bronquial principal permeable. Leve engrosamiento bronquial difuso. Pulmones adecuadamente insuflados, sin imágenes de condensación ni nódulos sospechosos. Escaso enfisema paraseptal y centroacinar en lóbulos superiores. Superficies pleurales y pericardio sin alteraciones. Engrosamiento de las paredes de los bronquios sgmentarios Corazón de tamaño normal. Grandes vasos mediastínicos de trayecto y calibre normales. Ateromatosis aórtica. No se observan linfonodos mediastínicos aumentados de tamaño. Esqueleto torácico sin lesiones de aspecto agresivo. Reservorio de quimioterapia en región pectoral derecha, con extremo distal en vena cava superior.

IMPRESIÓN:
Leve enfisema pulmonar. Engrosamiento de las paredes de los bronquios segmentarios de probable progen inflamatorio-infeccioso Ateromatosis aórtica.